TC de tórax

Hallazgos:
Examen técnicamente adecuado, con buena opacificación de la arteria pulmonar y sus ramas. No se observan defectos de llene en el árbol arterial pulmonar compatibles con trombos. Tronco de la arteria pulmonar de 23 mm de diámetro. Cámaras cardiacas de tamaño conservado, con relación VD/VI < 1. Grandes vasos mediastínicos sin alteraciones. Algunas placas ateromatosas aórticas No se observan linfonodos mediastínicos aumentados de tamaño. Superficies pleurales y pericardio sin alteraciones. Árbol traqueo-bronquial principal permeable. Tubo traqueal bajo, insinuado en el bronquio derecho. Atelectasias de los segmentos posteriores y laterales basales bilaterales, sin imágenes de condensación ni nódulos. Esqueleto torácico sin lesiones traumáticas ni infiltrativas evidentes. Sonda transesofágica con su extremo distal intra gástrico.

Impresión diagnóstica:
Examen sin evidencias de tromboembolismo pulmonar. Tubo traqueal bajo, insinuado en el bronquio derecho. Atelectasias segmentarias bibasales.